TC de tórax
Descripción de hallazgos: Vía aérea principal permeable. Escasas secreciones traqueales. Enfisema paraseptal substancial y centroacinar confluente. Retículo subpleural asociado a vidrio esmerilado y bronquiectasias por tracción de predominio en segmentos medio-inferiores, que ha progresado significativamente en extensión y severidad respecto a 2009, actualmente asociado a áreas de panalización en lóbulos inferiores. Nódulo sólido de bordes espiculados que contacta la pleura parietal en el segmento apicoposterior del LSI de 19 x 16 x 18 mm. Foco de condensación en la periferia del segmento basal posterior del LID de márgenes irregulares y una porción nodular, que mide aproximadamente 30 x 15 x 12 mm, y que se separa de la pleura por una fila de quistes subpleurales. No se observa derrame pleural. Corazón de tamaño normal. Calcificaciones coronarias. Pericardio fino. Grandes vasos mediastínicos de trayecto y calibre normal. Placas de ateromas calcificadas en la pared de la aorta y de vasos supraaórticos. Adenopatía subaórtica de 11 mm. Adenopatía hiliar izquierda de 9 mm. Calcificaciones mamarias bilaterales. Nódulo redondeado bien delimitado de 8 mm en el espesor del celular subcutáneo dorsal escapular izquierdo. No se observa lesiones óseas de aspecto agresivo.
Impresión: Nódulo altamente sospechoso en la periferia del LSI y foco de condensación con algunas características sospechosas en el LID. Se sugiere biopsia o PET/CT. Adenopatía subaórtica e hiliar izquierda. Significativa progresión de la enfermedad pulmonar intersticial difusa fibrosante, por su evolución y características impresiona corresponder a NSIP fibrosa. Enfisema pulmonar severo. Ateromatosis aortocoronaria y supraaórtica.